TC de tórax
Hallazgos: Vía aérea principal permeable. Se ha agregado un foco de relleno alveolar peribroncovascular en el lóbulo medio. El resto del compromiso nodular y de relleno alveolar bilateral persiste sin cambios significativos. Derrame pleural derecho severo, de mayor cuantía que en tomografía previa. Tubo de drenaje con extremo distal en el aspecto anterior del espacio pleural en el lóbulo inferior derecho. El derrame pleural izquierdo ha disminuido significativamente, actualmente es de cuantía leve. Defecto de llene hipodenso de la vena yugular interna derecha, compatible con trombo. Catéter central izquierdo con extremo distal en vena cava superior. Sonda enteral avanzada a abdomen. Estructuras del mediastino sin cambios significativos. Algunos linfonodos mediastínicos menores de 10 mm. Linfonodos cervicales inferiores de hasta 19 mm, sin cambios significativos.
Impresión diagnóstica: Derrame pleural derecho severo, de mayor cuantía que en examen previo. Significativa disminución del derrame pleural izquierdo. Foco de condensación del lóbulo medio. Trombosis parcial de vena yugular derecha.